Descripción de hallazgos: Vía aérea principal permeable. Bandas atelectásicas y opacidades en vidrio esmerilado bilaterales de aspecto hipoventilatorio. Trazas de enfisema centroacinar. No se observan nódulos sospechosos ni imágenes de condensación. Superficies pleurales sin alteraciones. Corazón de tamaño normal. Pericardio fino. Grandes vasos mediastínicos permeables y de calibre normal. No se observan adenopatías mediastínicas ni axilares. Tiroides de tamaño normal con nódulo hipodenso de 12 mm a derecha. Pequeño nódulo de 4 mm en el espesor del tejido celular subcutáneo de la pared anterior del tórax en línea media. No se identifican lesiones óseas de aspecto agresivo.
Impresión: Leve enfisema pulmonar. Nódulo tiroideo derecho. Pequeño nódulo en el tejido celular subcutáneo de la pared torácica anterior, indeterminado.